Tomografía computada de tórax

Hallazgos:
Tráquea y bronquios principales permeables. Nódulo subpleural de 5 mm en el segmento medial del lóbulo medio y nódulo subpleural calcificado de 3 mm en el segmento anterior del lobulo superior derecho, sin variaciones. No se observan otros nódulos ni focos de condensación. No hay derrame pleural. En el mediastino y los grandes vasos tienen configuración y calibre conservado. No se observan linfonodos hiliares o mediastínicos aumentados de tamaño. Corazón de tamaño normal.

Impresión:
Pequeño nódulo pulmonar en el segmento medial del lóbulo medio de aspecto indeterminado, sin variaciones. Pequeño nódulo calcificado de aspecto benigno.